Hallazgos:
Árbol traqueo bronquial principal permeable. No se observan imágenes de condensación ni nódulos pulmonares sospechosos. No se observa derrame pleural ni neumotórax. Superficies pleurales finas. Corazón de tamaño normal. Pericardio fino, sin derrame. Grandes vasos mediastínicos de calibre y trayecto normal. La aorta ascendente mide 23 mm y el tronco de la arteria pulmonar mide 21 mm. No se observan linfonodos mediastínicos aumentados de tamaño. Esqueleto óseo torácico sin lesiones.

Impresión:
Examen sin hallazgos significativos.